TC de tórax

Descripción de hallazgos:
Examen técnicamente adecuado, con buena opacificación de la arteria pulmonar y sus ramas. No se observan defectos de llene en el árbol arterial pulmonar compatibles con trombos. Tronco de la arteria pulmonar de 24 mm de diámetro. Cámaras cardiacas de tamaño conservado, con relación VD/VI < 1. Ateromatosis cálcica de arterias coronarias. Calcificación de válvula mitral y aortica Grandes vasos mediastínicos de calibre conservado. Múltiples pacas hipoecogenicas en arco aórtico y placas calcificadas en aorta descendente y vasos supraoaorticos. No se observan linfonodos mediastínicos aumentados de tamaño. Superficies pleurales y pericardio sin alteraciones. Árbol traqueo-bronquial principal permeable. Pulmones adecuadamente insuflados, sin imágenes de condensación ni nódulos> 4 mm Leve engrosamiento de las paredes bronquiales. Bandas atelectasia bibasales. Cambios degenerativos en columna dorsal Tiroides con aumento del diámetro anteroposterior de hasta 28 mm Imagen hipodensa de 6.5 mm en el segmento VIII, de aspecto quístico

Impresión diagnóstica:
Examen sin evidencias de tromboembolismo pulmonar Leve engrosamiento de las paredes bronquiales de asécto inflamatorio-infeccioso Ateromatosis aortica, vasos supraorticos y coronarias, sin estenosis significativa. Bocio difuso Cambios degenerativos en columna dorsal